TC de tórax
Hallazgos: Se logra adecuada opacificación de la arteria pulmonar, la cual es de calibre normal. No se observan defectos de llene endoluminales, sugerentes de tromboembolismo pulmonar hasta el nivel segmentario. Pulmones hipo insuflados. No se observa focos de condensación pulmonar. Árbol traqueo bronquial principal permeable. Derrame pleural bilateral leve. Vasos mediastínicos de configuración habitual. Calcificaciones coronarias. Múltiples adenopatías en la región cervical inferior y mediastínicas, en situación peri aórticas, para cardiacas, y paratraqueales, de hasta 12mm en su diámetro menor. Corazón levemente aumentado de tamaño. No hay signos de derrame pericárdico. Incidentalmente, se observa parcialmente el hígado de contornos nodulares, disminuido de tamaño, asociado a la presencia de circulación colateral y líquido libre intraabdominal.
Impresión diagnóstica: Examen negativo para tromboembolismo pulmonar actual. Múltiples adenopatías cervicales y mediastínicas. Signos de daño hepático crónico e hipertensión portal, se sugiere estudiar dirigidamente. Ateromatosis aórtica y coronaria. Leve cardiomegalia.